Descripción de hallazgos:
Árbol tráqueo bronquial principal permeable. No se observa focos de condensación. Finas bandas atelectásicas bibasales. No se observa nódulos de carácter sospechoso. Pericardio y superficies pleurales sin alteraciones. Corazón de tamaño normal. Grandes vasos mediastínicos sin alteraciones. El tronco de la arteria pulmonar mide 22 mm. No se observa linfonodos mediastínicos aumentados de tamaño. Esqueleto óseo torácico sin lesiones destructivas evidentes. En segmentos visibles de la región cervical baja a izquierda se identifica aumento densidad de las partes blandas y algunos linfonodos cervicales inferiores ipsilaterales aumentados de tamaño.

Impresión diagnóstica:
Estudio torácico sin hallazgos patológicos. Cambios inflamatorios en región cervical izquierda asociado a la presencia de adenopatías de aspecto reactivo.